Informe de TC de tórax

Hallazgos:
Se logra adecuado contraste a nivel de arteria pulmonar y ramas segmentarias. No se observan defectos de llene sugerentes de trombos. Arteria pulmonar a nivel de la bifurcación de calibre normal. Aorta de trayecto y calibre normal. Vasos supraaórticos sin alteraciones. No se observa imagen de disección o hematoma intramural. Cámaras cardiacas de tamaño normal, sin desviación de septo y con relación VD/VI menor a 1. Árbol tráqueo-bronquial principal permeable. Divertículo traqueal a nivel del tercio medio en pared posterior derecha, mide de 10 x 8 mm. Pulmones bien insuflados, sin imágenes de condensación ni nódulos. No se observa derrame pleural ni neumotórax. Linfonodos mediastínicos de tamaño normal. Corazón de tamaño normal. Incidentalmente se observa en el grupo caliciario superior del riñón izquierdo un cálculo de 3,3 mm.

Impresión:
Examen sin signos de aneurisma o síndrome aortico agudo. Pequeño divertículo traqueal Nefrolitiasis izquierda.